Tomografía computada de tórax

Hallazgos:
Tráquea y bronquios principales permeables. Engrosamiento difuso de paredes bronquiales en ambos pulmones, mayor en lóbulos inferiores. Tenue opacidad y aumento de densidad en vidrio esmerilado en las regiones superiores de ambos pulmones y en las regiones posteriores de lóbulos inferiores. En el segmento posterior del lóbulo inferior izquierdo se aprecia un pequeño foco de relleno alveolar. No se observa engrosamiento de septos ni de la cisura. Aorta de calibre normal. Aumento del diámetro del tronco de la arteria pulmonar (3,4 cm). Corazón difusamente aumentado de tamaño. Electrodo marcapaso en aurícula, ventrículo derecho y seno coronario. Electrodo de desfibrilación en vena cava y ventrículo derecho. Linfonodos mediastínicos aumentados de tamaño de hasta 1 cm de diámetro en la región paratraqueal.

Impresión:
Cardiomegalia. Las alteraciones visibles en el parénquima pulmonar podrían estar dadas por un compromiso infeccioso viral. El engrosamiento difuso de pared bronquial puede ser secundario a edema intersticial o inflamatorio.